Tomografía computada de tórax
Hallazgos: Arbol tráqueo bronquial principal permeables. Pequeño nódulo sólido de 3 mm en el segmento lateral del lóbulo medio. Focos de enfisema paraseptal de predominio en ambos lóbulos superiores. Corazón aumentado de tamaño a expensas de cavidades izquierdas. Vasos mediastínicos de calibre y trayecto conservados. Leve ateromatosis cálcica aorto coronaria y de vasos supraaórticos. Linfonodo cervical izquierdo de 12 mm en el eje menor. Linfonodos mediastínicos menores de 10 mm.. Lesiones de aspecto lítico de los cuerpos vertebrales L2 y L3. Barras de fijación y tornillos transpediculares.
Impresión: Control de linfoma no Hodgkin sin evidencias de diseminación torácica de su patología de base. Pequeño nódulo pulmonar derecho de aspecto indeterminado. Cardiomegalia a expensas de crecimiento de cavidades izquierdas. Leve ateromatosis aorto-coronaria y de vasos supraaórticos.